ANTECEDENTES CLÍNICOS:
Neumonía organizada. Control.

DESCRIPCIÓN DE HALLAZGOS:
Han regresado casi completamente la opacidades de relleno alveolar visualizados previamente. Actualmente se observa tenue vidrio esmerilado y imágenes lineales parenquimatosas bilaterales en los sitios donde previamente se encontraban las alteraciones. Elementos de sutura de una biopsia previa. No se observa derrame pleural. Aorta torácica y tronco de arteria pulmonar de calibre normal. Corazón de tamaño normal. No se observan linfonodos mediastínicos o hiliares aumentados de tamaño.

IMPRESIÓN DIAGNÓSTICA:
Regresión casi completa del compromiso pulmonar visualizado en estudios previos.